TC de tórax

Hallazgos:
Árbol tráqueo-bronquial principal permeable. Grandes vasos mediastínicos de trayecto y calibre normal. Pulmones bien insuflados, sin imágenes de condensación. Nódulo pulmonar sólido en el segmento posterior del lóbulo superior izquierdo de 5 mm mm.adyacente a la cisura con una pequeña burbuja áerea en su interior. Provoca retracción de la cisura pleural adyacente. Nódulo pulmonar solido de 2 mm en el lóbulo inferior izquierdo. No se observa derrame pleural. Algunos linfonodos hiliares izquierdos calcificados, no se observan linfonodos aumentados de tamaño. Corazón de tamaño normal.

Impresión diagnóstica:
Nódulos pulmonares de aspecto naturaleza indeterminad. Linfonodos calcificados hiliares izquierdos.